HALLAZGOS: Examen técnicamente adecuado, con buena opacificación de la arteria pulmonar y sus ramas. No se observan defectos de llene en el árbol arterial pulmonar compatibles con trombos. Tronco de la arteria pulmonar mide 22 mm de diámetro. Cámaras cardiacas de tamaño conservado, con relación VD/VI < 1. Grandes vasos mediastínicos sin alteraciones. No se observan linfonodos mediastínicos aumentados de tamaño. Superficies pleurales y pericardio sin alteraciones. Árbol traqueo-bronquial principal permeable. Nódulos centrolobulillares con disposición de "árbol en brote" en ambos segmentos superiores de los lóbulos inferiores, de mayor cuantía a izquierda donde además compromete en segmento basal posterior y lateral del LII, donde además asociada a opacidades parcheadas en vidrio esmerilado y un foco de condensación en el segmento superior del LII con extensión al segmento basal lateral, con broncograma aéreo, sin imágenes de cavitación. Esqueleto torácico sin lesiones traumáticas ni infiltrativas evidentes.
IMPRESIÓN: Examen sin evidencias de tromboembolismo pulmonar. Compromiso infeccioso de ambos segmentos superiores de los lóbulos inferiores, de mayor magnitud izquierda según lo descrito , que posiblemente corresponda a una TBC activa.